Tomografía computada de tórax
Hallazgos: Examen limitado por artefactos de movimiento, sólo evaluable hasta ramas segmentarias. No se observan defectos de llene en el árbol arterial pulmonar compatibles con trombos. Tronco de la arteria pulmonar de 24 mm de diámetro. Cámaras cardiacas de tamaño normal, con relación VD/VI < 1. Calcificaciones en el plano de los anillos valvulares aórtico y mitral. Ateromatosis cálcica aórtica y coronaria. No se observan linfonodos mediastínicos aumentados de tamaño. Pericardio sin alteraciones. Árbol traqueo-bronquial principal permeable. Opacidades con patrón en "árbol en brote" en ambos lóbulos superiores, más acentuadas en los segmentos anteriores. Moderado derrame pleural bilateral, mayor a derecha, con densidad de agua, sin signos de loculación. Nódulos tiroideos bilaterales, algunos de ellos parcialmente calcificados. Esqueleto torácico sin lesiones traumáticas ni infiltrativas evidentes. Dilatación de la vía biliar intra y extrahepática.
Impresión: Examen sin evidencias de tromboembolismo pulmonar. Moderado derrame pleural bilateral, mayor a derecha. Opacidades nodulares pulmonares en ambos lóbulos superiores, probablemente de origen inflamatorio. Ateromatosis cálcica aórtica y coronaria. Nódulos tiroideos bilaterales.